Descripción de hallazgos: Árbol traqueo-bronquial principal permeable. No se observa focos de condensación ni nódulos sospechosos. Superficies pleurales y pericardio sin alteraciones. Corazón de tamaño normal. Principales vasos mediastino de trayecto y calibre normales. No se observa adenopatías mediastínicas. El esqueleto óseo visualizado no muestra lesiones traumáticas ni destructivas. Reservorio de quimioterapia en el plano subcutáneo de la región pectoral izquierda, con extremo distal de su catéter en la aurícula derecha.
Impresión: Examen sin evidencia de diseminación torácica de primario conocido.